Tomografía computada de tórax
Hallazgos: Tráquea y bronquios permeables y de calibre normal. Derrame pleural bilateral leve a moderado con condensación de lóbulos inferiores en los segmentos posteriores y con aspecto de atelectasia pasiva. En el resto del parénquima se observan focos nodulares de ocupación del espacio aéreo, de ubicación peribronquial, algunos de ellos tenues en vidrio esmerilado y otros con broncograma aéreo en su interior. Grandes vasos de trayecto y calibre normal. La aorta ascendente mide 31 mm y la descendente 26 mm. El tronco de la arteria pulmonar principal mide 24 mm. Placas de ateroma calcificadas en aorta y arterias coronarias. Corazón de tamaño normal. Pericardio sin alteraciones. En la región mediastínica alta a izquierda se observa conglomerado ganglionar de 2,3 cm de diámetro. Se observan varios otros linfonodos en el mediastino, todos ellos menores de 10 mm.
Impresión: Derrame pleural bilateral y condensación atelectásica en segmentos posteriores de lóbulos inferiores. Focos de ocupación del espacio aéreo de morfología nodular en el parénquima que pueden corresponder a compromiso infeccioso o a compromiso pulmonar por el linfoma. Adenopatías mediastínicas superiores.